TC de tórax

Hallazgos:
Árbol traqueo bronquial principal permeable. Engrosamiento bronquial bilateral de contornos lisos. Pulmones hipoinsuflados. Se observa casi completa resolución de las múltiples opacidades en vidrio esmerilado y focos de condensación bilaterales presentes en el estudio previo. Actualmente sólo persiste un tenue aumento de la atenuación en vidrio esmerilado en ambos lóbulos inferiores de predominio peribronquial. Leve derrame pleural bilateral, mayor a derecha, asociado a fenómenos atelectásicos pasivos. Atelectasias subsegmentarias en lóbulo inferior izquierdo y língula. Cardiomegalia, con dilatación e hipertrofia de las paredes del ventrículo izquierdo. No se observa derrame pericárdico. Calcificaciones de paredes aórtica, del origen de los troncos supraaórticos y de arterias coronarias. Calcificación de la válvula mitral. Adenopatía paratraqueal inferior derecha de 12 mm en su eje menor, sin cambios. Tronco de la arteria pulmonar de 36 mm. Resto de grandes vasos mediastínicos de trayecto y calibre normales. Esqueleto torácico sin lesiones traumáticas ni infiltrativas evidentes.

Impresión diagnóstica:
Resolución casi completa de las múltiples opacidades en vidrio esmerilado y focos de condensación bilaterales presentes en estudio previo. Leve derrame pleural bilateral, asociado a fenómenos atelectásicos bibasales. Resto del estudio sin cambios significativos.